Tomografía computada de tórax
Hallazgos: Árbol tráqueo-bronquial principal permeable. Aorta y arteria pulmonar de trayecto y calibre normal. Como variante anatómica se observa tronco arteria subclavia derecha aberrante. Pulmones bien insuflados, sin imágenes de condensación. Las opacidades en el LSI y nódulos descritos en el TC del año 2010, permanecen sin cambios. No se observan nuevos nódulos. No se observa derrame pleural. No se observa linfonodos mediastínicos aumentados de tamaño. Corazón de tamaño normal.
Impresión: Examen sin cambios respecto a TC del 2010.